Informe de TC de tórax
Descripción de hallazgos: Árbol traqueobronquial principal permeable. Pulmones adecuadamente insuflados. No identifico imágenes de condensación. Tres nódulos en la periferia del segmento basal lateral del lóbulo inferior izquierdo, de aproximadamente 4 mm de diámetro cada uno (imagenes 193, 196 y 220). No se observan nódulos mayores de 5 mm. Superficies pleurales y pericardio sin alteraciones. Corazón de tamaño normal. Grandes vasos mediastínicos de trayecto y calibre normales. Pequeña placa ateromatosa parcialmente calcificada en el arco aórtico. No se observan linfonodos mediastínicos aumentados de tamaño. Esqueleto torácico sin lesiones agresivas. Leves cambios degenerativos de columna dorsal.
Impresión: Pequeños nódulos pulmonares basales izquierdos inespecíficos. Ateromatosis aórtica.